TC de tórax
Descripción de hallazgos: Árbol tráqueo-bronquial principal permeable. Grandes vasos mediastínicos de trayecto y calibre normal. Pulmones bien insuflados, sin imágenes de condensación. Nódulo poligonal de 5,5mm en el segmento anterior del lóbulo superior derecho, con aspecto de linfonodo pulmonar. Nódulo de 4mm calcificado en lóbulo medio. No se observa derrame pleural. No se observa linfonodos mediastínicos aumentados de tamaño. Corazón de tamaño normal. Deformidad y discreta disminución de altura del cuerpo vertebral T12 por aplastamiento de su plataforma superior.
Impresión diagnóstica: Nódulos de aspecto benigno en lóbulo superior derecho y medio.